Descripción de hallazgos: Árbol traqueo bronquial principal permeable. Se observa bronquio traqueal hacia el LSD. Pulmones adecuadamente insuflados. Condensación parcial del segmento anterior del LSI y língula, asociado a bandas parenquimatosas atelectásicas que traccionan la vía aérea adyacente y aumento atenuación en vidrio esmerilado. Pequeñas opacidades en vidrio esmeriladas peribronquiales de predominio en el lóbulo inferior izquierdo. Imagen quística del espacio aéreo aislado de 13 mm en el segmento superior del LII. No se observan nódulos pulmonares de aspecto sospechoso. Superficie pleural y pericárdica sin alteraciones. Corazón de tamaño normal. Grandes vasos mediastínicos de trayecto y calibre conservados, el tronco de la arteria pulmonar mide 24mm. Linfonodos hiliares izquierdo levemente aumentados de tamaño, de aspecto reactivo. Esqueleto óseo sin lesiones de aspecto traumático o infiltrativo.
Impresión diagnóstica: Condensación en el segmento anterior del LII y lingula, con pequeños focos bilaterales de vidrio esmerilado, que impresionan el contexto de un proceso inflamatorio-infeccioso.